TC de tórax
Hallazgos: Árbol tráqueo-bronquial principal permeable. Grandes vasos mediastínicos de trayecto y calibre normal. Se observan algunas placas ateromatosas calcificadas en el arco aortico y en los vasos principales. Pulmones bien insuflados, sin sombras de condensación ni nódulos. Bronquiectasias cilíndricas, con tapón mucoso, en el segmento anterior del lóbulo superior derecho. Banda atelectásica en el lóbulo medio. No se observa derrame pleural. No se observa linfonodos mediastínicos aumentados de tamaño. Corazón de tamaño normal. Pequeña hernia diafragmática posterior derecha con contenido adiposo.
Impresión: No se observa derrame pericárdico actualmente. Bronquiectasias cilíndricas en el segmento anterior del lóbulo superior derecho Ateromatosis aórtica.